Descripción de hallazgos: Vía aérea principal permeable. No se observan focos de condensación. Opacidades reticulares pulmonares bilaterales, de predominio periférico y basal, asociadas a bronquiectasias y bronquioelectasias por tracción, que han aumentado en cantidad y extensión respecto a estudios previos. No se observa panalización. Persisten dos nódulos pulmonares de 6 y 8 mm en segmento lateral del lóbulo medio y lingular superior, respectivamente, sin cambios. No se observa derrame pleural. Grandes vasos mediastínicos de calibre normal. Corazón de tamaño normal. Linfonodos mediastínicos de tamaño conservado.
Impresión: Enfermedad pulmonar difusa fibrótica con patrón de posible UIP, con progresión del compromiso respecto a estudio previo. Nódulos pulmonares bilaterales estables en tamaño.